TOMOGRAFÍA COMPUTADA DE TÓRAX

HALLAZGOS:
Arbol tráqueo bronquial principal permeable. No se observa linfonodos mediastínicos aumentados de tamaño. Cámaras cardíacas de tamaño normal. No se observa derrame pericárdico. Insuflación pulmonar adecuada. Arbol tráqueo bronquial principal permeable. Finas bandas atelectásicas en la base pulmonar derecha.

IMPRESIÓN:
Examen sin hallazgos patológicos significativos.